Informe de TC de tórax
Hallazgos: Árbol traqueo-bronquial principal permeable. Calcificación parcial de la pared traqueal en su tercio superior. Pulmones adecuadamente insuflados, sin imágenes de condensación ni nódulos. Superficies pleurales y pericardio sin alteraciones. Corazón de tamaño normal. Grandes vasos mediastínicos de trayecto y calibre normales. No se observan linfonodos mediastínicos aumentados de tamaño. Como hallazgo incidental se identifica esplenomegalia. Fracturas costales antiguas.
Impresión: Examen sin hallazgos patológicos en tórax.